Hallazgos:
Vía aérea principal permeable. No se observan focos de condensación. No se observa derrame pleural ni neumotórax. Superficies pleurales lisas. Grandes vasos mediastínicos de trayecto y calibre normales y permeables. Corazón de tamaño normal. Leve cantidad de líquido pericárdico. No se observan linfonodos mediastínicos ni hiliares aumentados de tamaño. Pequeña hernia diafragmática posterior derecha, con contenido adiposo. Imagen hipodensa tiroidea derecha de 4 mm. Reservorio de quimioterapia en la pared torácica izquierda con catéter con extremo en vena cava superior.

Impresión:
Examen sin evidencias de compromiso secundario intratorácico.